DESCRIPCIÓN DE HALLAZGOS:
Árbol traqueo-bronquial principal permeable. Ascenso diafragmático izquierdo y signos de lobectomía inferior izquierda. Focos de condensación y en vidrio esmerilado de distribución parcheada, de predominio peribroncovascular a izquierda. Pequeños nódulos menores de 4 mm pulmonares derechos. Tenues opacidades reticulares periféricas pulmonares derechas, inespecíficas. No se observan linfonodos mediastínicos aumentados de tamaño. Corazón de tamaño normal. Pericardio sin alteraciones. Aumento de calibre de aorta ascendente hasta 41 mm. Ateromatosis calcificada y sus ramas supraaórticas y coronarias. No se observa derrame pleural. Calcificación pleural izquierda. Linfonodos mediastínicos de hasta 9 mm. Esqueleto torácico sin lesiones destructivas. Vía biliar extrahepática de hasta 10 mm, con contenido denso en el colédoco.

IMPRESIÓN DIAGNÓSTICA:
Focos de condensación izquierdos, compatibles con neumonia. Dilatación de aorta ascendente. Ateromatosis aortocoronaria. Signos de coledocolitiasis.